Informe de TC de tórax

Hallazgos:
Árbol traqueo bronquial principal permeable. Enfisema centrolobulillar y paraseptal, sin cambios. No se observa imágenes de condensación. Las opacidades nodulares descritas en control previo de hasta 5 mm, en segmento lingular inferior (imagen 195), en LSI (imágenes 135 y 170 respectivamente) y en segmento anterior del LSD (imagen 144) no muestran cambios. No han aparecido nuevos nódulos pulmonares mayores de 4 mm. Retículo intralobulillar y opacidades lineales irregulares periféricas en ambos LI, sin variación significativa. Superficies pleurales y pericardio sin alteraciones. Corazón de tamaño normal. Placas calcificadas en vasos coronarios. Grandes vasos mediastínicos de calibre y trayecto normales. Algunas placas ateromatosas hipodensas en aorta descendente. No se observa linfonodos mediastínicos ni axilares aumentados de tamaño. Esqueleto torácico sin lesiones destructivas ni infiltrativas evidentes. Columna dorsal con algunos cambios degenerativos. Reservorio de quimioterapia pectoral derecho, con catéter venoso yugular con extremo distal en vena cava superior. Dilatación del esófago torácico distal.

Impresión diagnóstica:
Pequeños nódulos pulmonares bilaterales, estables. Enfisema pulmonar y signos de compromiso intersticial inicial, sin variación significativa. Ateromatosis aortocoronaria.